Hallazgos: Vía aérea principal permeable, con leve engrosamiento parietal. Bronquiectasias en el segmento anterior del lóbulo superior derecho y en el lóbulo medio, con algunas impactaciones mucosas. Secreciones en bronquio fuente izquierdo. No se observa focos de condensación. Nódulo completamente calcificado en el lóbulo inferior izquierdo, benigno. Pequeños nódulos de 3 mm en el segmento basal anterior del lóbulo inferior derecho (imagen de 202) y de 4 mm en el segmento basal anteromedial del lóbulo inferior izquierdo (265). No se observa derrame pleural. Grandes vasos mediastínicos de calibre conservado. Corazón de tamaño normal, sin derrame pericárdico. Calcificaciones en arterias coronarias. Algunos linfonodos mediastínicos, no mayores de 10 mm. Linfonodos calcificados en el hilio pulmonar izquierdo. Esqueleto torácico sin lesiones destructivas.
Impresión: Bronquiectasias en lóbulo superior derecho y lóbulo medio. Pequeños nódulos pulmonares bilaterales de naturaleza indeterminada. Ateromatosis coronaria.